Hallazgos:
Tráquea y bronquios principales permeables. Campos pulmonares bien expandidos. No hay condensación. No hay nódulos. Corazón de tamaño normal. No hay derrame pleural ni pericárdico. Corazón de tamaño normal. No hay adenopatías mediastínicas.

Impresión:
Examen sin signos de compromiso torácico.